Informe de TC de tórax
Descripción de hallazgos: Se logra adecuado contraste en tronco de la arteria pulmonar, de ramas principales y arterias subsegmentarias. No se identifican defectos de llene en el árbol arterial pulmonar sugerentes de tromboembolismo. Grandes vasos mediastínicos de calibre normal. Tronco de la arteria pulmonar de calibre normal, mide 25 mm. Corazón de tamaño normal. Relación VD/ VI menor de 1. Superficie pleural y pericardio sin alteraciones. No se identifican áreas de condensación pulmonar ni nódulos pulmonares sospechosos. Atelectasia subsegmentaria en lóbulo inferior derecho. No se identifican adenopatías mediastínicas ni axilares. Esqueleto torácico sin lesiones óseas infiltrativas ni destructivas evidentes. Hemangioma en cuerpo vertebral de T12. Costillas cervicales. Moderada circulación colateral en pared torácica derecha.
Impresión: Examen sin evidencias de tromboembolismo pulmonar.